TC de tórax
Hallazgos: Tráquea y bronquios permeables y de calibre normal. Parénquima pulmonar de estructura conservada. No se observan nódulos pulmonares. Superficies pleurales normales. La aorta ascendente mide 32 mm., la descendente 26 mm. El tronco de la arteria pulmonar mide 26 mm. Corazón de tamaño normal. Linfonodos hiliares y mediastínicos sin alteración. Calcificaciones parietales aórticas y en arterias coronarias. Disminución de altura de la plataforma superior de la 7° vértebra dorsal.
Impresión: Ateromatosis aórtica y de arterias coronarias. Aplastamiento vertebral parcial de la 7° vértebra dorsal, más probablemente secundario a osteopenia.